Descripción de hallazgos:
Árbol traque-bronquial principal permeable. Pulmones sin imágenes de condensación. Se observa nódulo calcificado en el segmento posterior del lóbulo superior derecho de 3mm (imagen 105), de similares características que examen previo. No se observan otros nódulos. Superficies pleurales y pericardio sin alteraciones. Corazón de tamaño normal. Grandes vasos mediastínicos de trayecto y calibre normales. No se observan linfonodos mediastínicos mayores de 10mm. Esqueleto torácico sin lesiones.

Impresión diagnóstica:
Nódulo calcificado del segmento posterior del lóbulo superior derecho sin cambios.